Informe de TC de tórax
Hallazgos: Se obtiene adecuada representación del territorio vascular aórtico y sus ramas, además de las arterias pulmonares, observando aorta torácica de calibre normal sin alteraciones parietales significativas, troncos supraaórticos permeables. Se observa una fina rama arterial en relación a colgajo de la pared torácica anterior, permeable. Durante las fases de este estudio no se demostró sangrado activo. Voluminoso hematoma de las partes blandas del hemitórax anterior de predominio a izquierda, donde alcanza diámetros aproximados de 13 x 5 por 15 cm, burbujas de gas por cirugía reciente en la pared torácica anterior. Drenaje mediastínico subxifoideos con extremo distal a nivel del tronco venoso izquierdo, aumento de la densidad del tejido adiposo del mediastino anterior difuso sin identificar colecciones mediastínicas delimitadas actuales. Arteria pulmonar de calibre normal, y se observa adecuada permeabilidad de sus ramas lobares y segmentarias. Derrame pleural izquierdo leve cuantía y derecho muy escaso. Drenaje percutáneo dirigido hacia la cavidad pleural derecha. Tráquea y bronquios principales permeables, cánula de traqueostomía bien posicionada, escasas secreciones adosadas a los de la tráquea. Pulmones poco insuflados con atelectasia parcial de lóbulos inferiores. No pequeña imagen quística de contenido aéreo en lóbulo inferior derecho de aproximadamente 30 mm, evolutiva de infarto pulmonar. Nódulo de 8 mm en lóbulo inferior derecho (imagen 199). Vía venosa derecha con extremo en el tronco venoso derecho. Extenso defecto óseo del esternón.
Impresión diagnóstica: Extenso hematoma de las partes blandas asociado cambios postquirúrgicos en la pared anterior del tórax, no se demostró sangrado activo. Derrame pleural bilateral mayor izquierda. Lesión cavitaria del lóbulo inferior derecho, evolutiva de infarto pulmonar. Nódulo pulmonar de naturaleza indeterminada. Cambios inflamatorios del tejido adiposo mediastínico, sin colecciones delimitadas